Informe de TC de tórax

Hallazgos:
Tráquea y bronquios principales permeables. Leve dilatación bronquial central cilíndrica difusa, mayor en las bases. Las tenues áreas parcheadas bilaterales de vidrio esmerilado peribroncovascular, mayores en las bases, permanecen estables. No se observa focos de condensación ni nódulos pulmonares de carácter sospechoso. Nodulillos bilaterales superiores de hasta 3 mm, sin cambios. No se identifica derrame pleural ni pericárdico. Corazón de tamaño conservado. Calcificaciones en arterias coronarias. Ateromatosis calcificada aórtica y de los vasos supraaórticos. Dilatación focal hasta 33 mm de la aorta descendente, a la altura de la vena pulmonar inferior izquierda. Catéter venoso central yugular derecho, con extremo distal en vena cava superior. No se observan linfonodos mayores a 10 mm. No se observan lesiones óseas traumáticas ni infiltrativas. Nódulo suprarrenal izquierdo de 26 mm, con densidad de 3UH, compatible con adenoma. Nódulo hipodenso cortical renal izquierdo, de aspecto quístico.

Impresión:
Vidrio esmerilado bilateral, sin cambios significativos con respecto estudio previo, pudiera reflejar enfermedad pulmonar intersticial o hemorragia alveolar. Leve dilatación bronquial difusa. Ateromatosis aortocoronaria, dilatación de aorta descendente.